DESCRIPCIÓN DE HALLAZGOS: Vía aérea principal permeable. Leve enfisema pulmonar paraseptal. Persiste opacidad pulmonar focal con broncograma aéreo en el segmento apical del lóbulo superior derecho, mide 12 mm en su diámetro mayor, no ha variado en morfología. Nódulo en vidrio esmerilado de 6 mm del mismo segmento (imagen 63), también sin cambios. Pequeñas opacidades en vidrio esmerilado periféricas poco definidas en el lóbulo inferior derecho, que tampoco han variado. Densidades nodulares pequeñas mal definidas centrolobulillares periféricas en los lóbulos superiores. No se observan focos de condensación ni derrame pleural. Tiroides aumentada de tamaño. Grandes vasos mediastínicos de calibre normal. Corazón de tamaño normal, no se observa derrame pericárdico. Calcificaciones en arterias coronarias y en la aorta. Hernia hiatal por deslizamiento. Sin lesiones óseas de carácter agresivo. No se identificaron adenopatías, algunos linfonodos hiliares izquierdos calcificados.
IMPRESIÓN: Opacidad nodular focal del lóbulo superior derecho y nódulos pulmonares derechos, estables respecto a último control. Enfisema pulmonar y algunos signos de bronquiolitis respiratoria en relación con hábito tabáquico. Ateromatosis aortocoronaria. Hernia hiatal. Bocio difuso.